TC DE TÓRAX

HALLAZGOS:
Vía aérea principal permeable. Escasas secreciones en el lumen de la tráquea. Compromiso pulmonar bilateral difuso caracterizado por extensas bronquiectasias y bronquioloectasias por tracción, asociadas a algunas opacidades reticulares y con presencia de áreas de panal, de distribución periférica, de predominio en el lóbulo inferior derecho y lóbulo medio. Enfisema paraseptal de predominio en lóbulos superiores. Masa pulmonar periférica en el segmento ápico - posterior del lóbulo superior izquierdo, de bordes irregulares, que mide aproximadamente 37 x 37 mm, con gas en su espesor y predominantemente de baja densidad, sin realce tras la administración de medio de contraste, de aspecto necrótico. No se observa derrame pleural. Imagen nodular pleural basal posterior izquierda de 12 mm, parcialmente calcificada. Leve neumotórax derecho y laminar a izquierda. Grandes vasos mediastínicos de trayecto y calibre conservados. Calcificaciones parietales aórticas y en el origen de la arteria subclavia izquierda. Corazón de tamaño normal. Calcificaciones en arterias coronarias. Linfonodos mediastínicos de hasta 10 mm en la región subaórtica. Burbujas de gas en el mediastino medio. Pequeñas imágenes hipodensas tiroideas derechas, de hasta 5 mm. Esqueleto torácico sin lesiones destructivas. Posible nódulo suprarrenal izquierdo.

IMPRESIÓN:
Masa pulmonar del lóbulo superior izquierdo, que pudiera ser de origen neoplásico o de naturaleza infecciosa. Enfisema asociado a fibrosis pulmonar. Neumotórax bilateral, mayor a derecha. Mínimo neumomediastino. Ateromatosis aórtica, supraaórtica y de arterias coronarias. Nódulos tiroideos derechos.